Informe de TC de tórax
Descripción de hallazgos: Árbol tráqueo-bronquial principal permeable, con tubo endotraqueal a 31 mm de la carina. Atelectasias de ambos lóbulos inferiores sin cambios. Atelectasias subsegmentarias del lóbulo medio y de la língula. No se identifican nuevas opacidades del parénquima pulmonar. Aumento del derrame pleural bilateral, de mayor cuantía a izquierda, sin realce periférico. Hay algunos ganglios reactivos basales anteriores derechos. Grandes vasos mediastínicos de trayecto y calibre normal. Corazón de tamaño normal, sin derrame pericárdico. Catéteres venosos yugulares internos bilaterales con extremo distal en vena cava superior. Sonda en lumen esofágico.
Impresión diagnóstica: Derrame pleural con predominio izquierdo de leve mayor cuantía que en examen previo. Atelectasias basales bilaterales sin cambios significativos.